Tomografía computada de tórax

Descripción de hallazgos:
Arbol tráqueo bronquial principal permeable y de calibre conservado. Grandes vasos de calibre y trayecto normales. Pulmones adecuadamente insuflados. No se observan imágenes de condensación. Banda atelectásica subsegmentaria basal izquierda. No se observan nódulos mayores de 3 mm. No se observa derrame pleural ni neumotórax. No se observan linfonodos mediastínicos mayores a 10 mm. Corazón de tamñao normal.

Impresión:
Examen sin hallazgos significativos.